TOMOGRAFÍA COMPUTADA DE TÓRAX

HALLAZGOS:
Examen técnicamente adecuado, con buena opacificación de arteria pulmonar y sus ramas. No se observan defectos de llene en el árbol arterial pulmonar compatibles con trombos. El tronco arteria pulmonar es de 25 mm de diámetro. Marcado aumento de tamaño cardíaco a expensas cavidades cardiacas izquierdas, en particular del VI. Dispositivo de marcapaso bicameral en región pectoral izquierda, con electrodos cuyos extremos distales se ubican en aurícula y ventrículo derechos. Aorta torácica de calibre normal en todos sus segmentos. Linfonodo pre vascular a derecha aumentado de tamaño de hasta 12 mm. Superficies pleurales y pericardio sin alteraciones. Árbol traqueobronquial principal permeable. Pulmones hipoinsuflados, sin focos de condensación ni nódulos pulmonares mayores de 6 mm metro. Opacidades en vidrio esmerilado en campo pulmonar izquierdo izquierdo posiblemente por hipoinsuflación. Engrosamiento liso de los septos y peribroncovascular, de aspecto congestivo. Esqueleto torácico sin lesiones agresivas.

IMPRESIÓN DIAGNÓSTICA:
Examen sin evidencia de tromboembolismo pulmonar. Cardiomegalia a expensas de cavidades cardíacas izquierdas. Signos de congestión pulmonar. Adenopatía prevascular derecha, inespecífica.